Hallazgos:
Examen técnicamente adecuado, con buena opacificación de la arteria pulmonar y sus ramas. No se observan defectos de llene en el árbol arterial pulmonar compatibles con trombos. Tronco de la arteria pulmonar de 30 mm de diámetro con dilatación de su sus troncos pulmonares principales mayor a izquierda. Cámaras cardiacas de tamaño conservado, con relación VD/VI >1, por crecimiento del VD. Grandes vasos mediastínicos de trayecto habitual, con pequeñas placas de ateroma marginales tercio proximal de la subclavia izquierda y en el arco aórtico. No se observan linfonodos mediastínicos aumentados de tamaño. No se observa derrame pleural ni pericárdico. Árbol traqueo-bronquial principal permeable. Engrosamiento pleuropulmonar apical bilateral de aspecto cicatricial, asociado a quistes pulmonares subpleurales de hasta 26 mm. Extensas opacidades reticulares subpleurales bilaterales, de predominio en segmentos basales y con panalización, la, que ha ido aumentando respecto estudio previo. no se observan focos de condensación. Bronquielectasias y bronquiectasias bilaterales por tracción. Esqueleto torácico con cambios degenerativos.

Impresión:
Examen sin evidencia de TEP. Crecimiento de ventrículo derecho asociado a leve dilatación de la arteria pulmonar, que puede estar en contexto de hipertensión pulmonar. Ateromatosis aórtica. Enfermedad pulmonar intersticial con progresión de la fibrosis pulmonar. Bronquiectasias.